TOMOGRAFÍA COMPUTADA DE TÓRAX
DESCRIPCIÓN DE HALLAZGOS: Examen técnicamente adecuado, con buena opacificación de la arteria pulmonar y sus ramas. No se observan defectos de llene en el árbol arterial pulmonar compatibles con trombos. Tronco de la arteria pulmonar de 27 mm de diámetro. Cámaras cardiacas de tamaño conservado, con relación VD/VI < 1. Grandes vasos mediastínicos sin alteraciones. No se observan linfonodos mediastínicos aumentados de tamaño. Superficies pleurales y pericardio sin alteraciones. Árbol traqueo-bronquial principal permeable. No se observan focos de condensación ni nódulos pulmonares mayores de 5 mm. Moderado derrame pleural bilateral asociado a atelectasias pasivas de ambos lóbulos inferiores. Esqueleto torácico sin lesiones. Catéter venoso yugular derecho con extremo distal en la aurícula derecha.
IMPRESIÓN: Examen sin evidencias de tromboembolismo pulmonar. Moderado derrame pleural bilateral asociado a atelectasias pasivas bibasales.